TC de tórax

Hallazgos:
Persiste el pequeño nódulo sólido de 4 mm en el lóbulo medio, con características de linfonodo intrapulmonar, sin cambios. No han aparecido otros nódulos pulmonares. Algunas imágenes de impactación mucosa bronquial en el segmento medial del lóbulo medio y en lóbulos inferiores. Grandes vasos mediastínicos permeables y de calibre normal. Corazón de tamaño normal, pericardio sin alteraciones. Reservorio de quimioterapia en región pectoral derecha, con extremo distal del catéter insinuado en aurícula derecha. No se observa linfonodos mediastínicos aumentados de tamaño. Compromiso óseo difuso de aspecto secundario, sin cambios

Impresión:
Pequeño nódulo pulmonar compatible con linfonodo intrapulmonar, estable. Compromiso óseo difuso, sin variaciones.